Descripción de hallazgos:
Tráquea y bronquios principales permeables. No se observa imágenes de condensación. Pequeños nódulos pulmonares bilaterales sólidos, el mayor bilobulado de 7 mm en el segmento basal posterior del lóbulo inferior izquierdo. Superficies pleurales y pericardio sin alteraciones. Corazón de tamaño normal. Grandes vasos mediastínicos de trayecto y calibre conservados. Ateromatosis calcificada aórtica y supraaórtica. No se identifica linfonodos mediastínicos mayores a 10 mm. No se observa lesiones óseas infiltrativas ni destructivas. Pequeños nódulos tiroideos hipodensos izquierdos. Calcificaciones en el seno renal izquierdo, sin hidronefrosis. Pequeño quiste simple cortical renal izquierdo.

Impresión:
Nódulos pulmonares bilaterales de aspecto indeterminado. Ateromatosis calcificada aórtica y supraaórtica. Nódulos tiroideos izquierdos. Nefrolitiasis izquierda no obstructiva.